Descripción de hallazgos:
Árbol tráqueo-bronquial principal permeable. Grandes vasos mediastínicos de calibre y trayecto normal. Placas de calcio en la pared aórtica. Moderado enfisema centrolobulillar. Pulmones sin imágenes de condensación. Numerosos pequeños nódulos periféricos en los lóbulos superiores cuya ubicación con respecto al lobulillo no se encuentra bien definida. Múltiples linfonodos aumentados de tamaño praratraqueales, subcarinales, en ventana aorto pulmonar e hiliares bilaterales, el mayor de ellos hiliar izquierdo de 14 mm en el eje menor. No se observa derrame pleural ni neumotórax. Corazón de tamaño normal.

Impresión:
Adenopatías mediastínicas e hiliares bilaterales. Plantean el diagnóstico diferencial entre enfermedad metastásica y reacción sarcoidea Moderado enfisema centrolobulillar.